TOMOGRAFÍA COMPUTADA DE TÓRAX

HALLAZGOS:
Árbol traqueo bronquial principal permeable. En relación a ambos ápices pulmonares han desaparecido las imágenes de vidrio esmerilado visualizadas en examen previo, identificándose pequeños focos de relleno alveolar y vidrio esmerilado de menor extensión que el compromiso visualizado el 20 de abril. Derrame pleural izquierdo de leve a moderada cuantía, asociado a atelectasia parcial del lóbulo inferior izquierdo, similar al estudio anterior. Corazón de tamaño normal. Regresión de la atelectasia basal derecha y el derrame. Derrame pericárdico leve. Grandes vasos mediastínicos de calibre y trayecto conservado. El tronco de la arteria pulmonar mide 28 mm y la aorta ascendente mide 36 mm. No se observan lesiones óseas destructivas en este examen. No se observan linfonodos mayores a 10 mm.

IMPRESIÓN:
Pequeños focos de relleno alveolar apicales inespecíficos, de menor extensión que en estudio previo. Derrame pleural izquierdo de leve a moderado, asociado atelectasia parcial del lóbulo inferior izquierdo. Derrame pericárdico leve.